Descripción de hallazgos: Examen limitado por artefacto de movimiento respiratorio y en espiración. Tráquea y bronquios principales permeables. Engrosamiento de las paredes bronquiales hacia los lóbulos inferiores. La masa descrita en el estudio previo en el LSI actualmente de mayor tamaño mide 35 x 22 mm. (Previo 33x19). No se identifican nuevos nódulos sospechosos. No se observa focos de condensación. Derrame pleural bilateral el derecho de mayor cuantía, actualmente moderado, el izquierdo laminar, asociado a atelectasias pasivas. No se observa derrame pericárdico. Corazón de tamaño normal. Calcificación de arterias coronarias. Grandes vasos mediastínicos de calibre y trayecto conservado. Ateromatosis aórtica y de ramas supraaórticas. Linfonodos en cadena mamaria interna izquierda de hasta 5 mm. Linfonodo paratraqueal inferior derecho calcificado, sin cambios. Fracturas costales antiguas bilaterales.
Impresión diagnóstica: Masa retráctil del lóbulo superior izquierdo de mayor tamaño que en estudio previo. Derrame pleural bilateral, moderado a derecha y laminar a izquierda. Resto del estudio sin cambios significativos.